Tomografía computada de tórax
Hallazgos: Vía aérea principal de calibre normal, permeable. Campos pulmonares sin focos de condensación ni nódulos sospechosos. Pequeño nódulo calcificado de 2 ml en el segmento lateral del lóbulo superior derecho. Superficies pleurales y pericárdicas sin alteraciones. No se observan linfonodos mediastínicos mayores de 10 mm. Grandes vasos mediastínicos sin alteraciones. Placa de ateroma marginal a nivel de la porción bulbar del seno coronariano derecho de la aorta ascendente y otras más pequeñas en la aorta descendente. Extensa ateromatosis coronaria. Columna dorsal presenta cambios degenerativos nuevos nuevo espondilosis multisegmentaria y algunos signos de osteocondrosis.
Impresión: Ateromatosis coronaria. Placas ateromatosas cálcicas en la raíz aórtica y en la aorta descendente intratorácica.